Hallazgos:
Cánula de traqueostomía bien posicionada, a 73 mm de la carina. Tráquea y grandes bronquios permeables, de calibre normal. Parénquima pulmonar regularmente insuflado, opacidades lineales periféricas, trazas de enfisema. Nódulos pulmonares menores de 4 mm, que permanecen estables. No hay adenopatías hiliares ni mediastínicas. Ateromatosis aórtica y leve ectasia de aorta ascendente, la que mide 43 mm, sin cambios. Marcapasos en pared torácica superior izquierda con electrodos en la aurícula y región apical del VD. Resto del estudio sin cambios.

Impresión diagnóstica:
Pequeños nódulos pulmonares estables. Resto del estudio sin variación significativa respecto a estudio previo.